TC de tórax
Descripción de hallazgos: Tubo traqueal situado a 9 mm de la carina, en posición baja. Examen técnicamente adecuado, con buena opacificación de la arteria pulmonar y sus ramas. En examen actual ya no se observa el defecto de llene en las rama arteriales para el segmento basal posterior del lóbulo inferior izquierdo, lo que sugiere repermeabilización. No se han agregado nuevos defectos de llene sugerentes de trombos. Se han agregado opacidades en vidrio esmerilado y leve engrosamiento septal, de aspecto congestivo. Aumento del compromiso atelectásico bilateral, con atelectasia parcial del lóbulo superior derecho y casi total de ambos lóbulos inferiores. Aumento de derrame pleural de forma bilateral, siendo de hasta moderado a derecha. Pequeña opacidad nodular en segmento anterior del lóbulo superior derecho, inespecífica. Tronco de la arteria pulmonar de 24 mm de diámetro. Cámaras cardiacas de tamaño conservado, con relación VD/VI < 1. No se observa derrame pericárdico. Calcificaciones de vasos coronarios y en el plano valvular aórtico. Grandes vasos mediastínicos de trayecto y calibre conservados. Extensa ateromatosis aórtica y de vasos supraaórticos conocida. Persiste la lesión hiliar derecha y las adenopatías hiliares y mediastínicas conocidas, parcialmente caracterizables en este estudio. Catéter venoso yugular derecho y sonda enteral cursando por el esófago torácico, sin cambios.
Impresión: Control de tromboembolismo pulmonar segmentario basal izquierdo, con signos de repermeabilización. Se han agregado signos de congestión pulmonar. Aumento del derrame pleural bilateral, asociado a mayor compromiso atelectásico bilateral. Tubo traqueal de ubicación baja. Resto del examen sin variaciones relevantes que consignar.